TC de tórax
Hallazgos: El árbol tráqueo bronquial principal se observa permeable. Las estructuras vasculares mediastínicas no presentan alteraciones. No se observan linfonodos mediastinicos aumentados de tamaño. Han desaparecido los nódulos pulmonares visibles en tomografía previa. Corazón de tamaño normal. No se observa derrame pericárdico. No se observa derrame pleural.